Tomografía computada de tórax

Hallazgos:
Árbol tráqueo-bronquial principal permeable. Tubo endotraqueal a 4,8 cm. de la carina. Grandes vasos mediastínicos de trayecto y calibre normal. Extenso foco de condensación del lóbulo inferior derecho. Numerosas opacidades en vidrio esmerilado multisegmentarias, bilaterales, algunas se asocian a pequeños focos de condensación periférica. Moderado derrame pleural bilateral mayor a derecha, no se observa realce pleural. No se observa linfonodos mediastínicos aumentados de tamaño. Corazón de tamaño normal. No se observa derrame pericárdico. Sonda nasoenteral ubicada en esófago, con extremo distal ubicado en estómago. Vía venosa central en vena cava superior.

Impresión:
Condensación del lobulo inferior derecha asociado opacidades en vidrio esmerilado multisegmentarias, hallazgos compatibles con neumonia multilobar, asociado a moderado derrame pleural bilateral mayor a derecha.